Tomografía computada de tórax
Hallazgos: Al extenso compromiso pulmonar caracterizado fundamentalmente por opacidad en vidrio esmerilado y algunos signos sugerentes de fibrosis pulmonar se ha agregado focos de condensación en los segmentos basales de ambos lóbulos inferiores y segmento superior de los lóbulos inferiores compatibles con focos neumónicos. Ha aparecido además derrame pleural de leve a moderada cuantía. No se observa neumotórax. El árbol traqueo bronquial principal se observa permeable. No se observa imágenes de trombos en arterias pulmonares hasta el nivel segmentario. Cámaras cardíacas de tamaño normal.